Hallazgos:
Árbol tráqueo-bronquial principal de calibre normal.. Atelectasia parcial de ambos lóbulos inferiores. No se identifican nódulos mayores de 3 mm. No se observa derrame pleural. No se observa linfonodos mediastínicos aumentados de tamaño. Grandes vasos mediastínicos de trayecto y calibre normal. Corazón de tamaño normal. No se identifica derrame pericárdico. Deformidad del segundo arco costal anterior.

Impresión diagnóstica:
Focos de condensación y atelectasia parcial de ambos lóbulos inferiores.